Informe de TC de tórax

Descripción de hallazgos:
Árbol traqueo-bronquial principal permeable. Pulmones adecuadamente insuflados, sin imágenes de condensación. Tenues opacidades tipo “árbol en brote “hacia al lóbulo medio y basal bilateral, compatible con bronquiolitis infecciosa. Pequeño nódulo de 5 mm, de aspecto inespecífico, del lóbulo medio. Superficies pleurales y pericardio sin alteraciones. Grandes vasos mediastínicos sin alteraciones. Linfonodos mediastínicos de tamaño normal. Leve aumento de tamaño cardíaco. Esqueleto torácico sin signos de fractura. En cortes abdominales altos, destaca calculo vesicular, mide 18 mm.

Impresión diagnóstica:
Tenues opacidades tipo “árbol en brote “ en lóbulo medio y basal bilateral, compatibles con bronquiolitis infecciosa. Pequeño nódulo pulmonar, de aspecto inespecífico, en el lóbulo medio. Colelitiasis.